TOMOGRAFÍA COMPUTADA DE TÓRAX

HALLAZGOS:
Árbol traqueobronquial principal permeable. No se observa foco de condensación ni nódulos sospechosos. Superficies pleurales y pericardio sin alteraciones. Corazón de tamaño normal. Grandes vasos mediastínicos de trayecto y calibre conservados. No se observan linfonodos mediastínicos mayores de 10 mm. En el esqueleto torácico no se observan lesiones traumáticas ni destructivas. Engrosamiento y aumento en la atenuación del celular subcutáneo de la pared anterior del tórax.

IMPRESIÓN:
Edema del tejido celular subcutáneo de la pared anterior del tórax, como hallazgo inespecífico. Resto del examen sin hallazgos patológicos.